HALLAZGOS:
Árbol traqueo-bronquial permeable. Persisten las opacidades nodulares y subpleurales en vidrio esmerilado, las que han disminuido de densidad y extensión. Escasas imágenes quísticas, sin cambios. Persiste atelectasia subsegmentaria en la língula. Nódulos sólidos de menos de 3 mm (imagen 54, 72), sin cambios. Superficies pleurales y pericardio sin alteraciones. Corazón de tamaño normal. Grandes vasos mediastínicos de calibre y trayecto normales. Ateromatosis cálcica de la aorta. No se observan linfonodos aumentados de tamaño. Esqueleto torácico sin lesiones traumáticas ni destructivas. IMPESION: Opacidades nodulares en vidrio esmerilado de menor densidad y extension respecto a estudio previo. Pequeños nódulos sólidos de aspecto indeterminado, sin cambios.